Informe de TC de tórax
Hallazgos: Árbol traqueo-bronquial principal permeable. No se observa imágenes de condensación ni nódulos sospechosos. Pequeños nódulos bilaterales de hasta 4 mm, sin cambios. Bandas atelectásicas subsgmentarias bibasales, sin cambios. Se ha retirado la vía venosa central derecha. El tronco de la arteria pulmonar mide 29 mm. Aumento de tamaño de las adenopatías prevasculares, subcarinales, cervicales inferiores, paracardiaca derecha y mamarias internas izquierdas de hasta 12 mm. Nódulos con densidad de partes blandas paravertebrales bilaterales a la altura de T9, sin cambios. Leve derrame pleural derecho que no estaba presente en estudio previo. Se ha retirado el catéter de hemodiálisis. Resto del estudio sin cambios significativos.
Impresión: Aumento de tamaño de las adenopatías prevasculares, subcarinales, cervicales inferiores, paracardiaca derecha y mamarias internas. Leve derrame pleural derecho. Resto del estudio sin cambios significativos.